Informe de TC de tórax
Hallazgos: Vía aérea principal permeable. No se observa imágenes de condensación. Enfisema centrolobulillar bilateral leve. Nódulo pulmonar de 2 mm en el segmento apicoposterior del lóbulo superior izquierdo (imagen 59) y nódulo de 4 mm en segmento basal lateral del lóbulo inferior izquierdo (imagen 132), sin variaciones de tamaño respecto a examen previo. Pequeño nódulos pulmonares bilaterales calcificados benignos. No se observa derrame pleural ni neumotórax. Grandes vasos mediastínicos de trayecto y calibre conservados. Corazón de tamaño normal. Linfonodos mediastínicos de tamaño normal. Aumento de tamaño difuso de la glándula tiroides.
Impresión: Pequeños nódulos pulmonares izquierdos de naturaleza indeterminada, estables en tamaño. Enfisema pulmonar leve. Bocio difuso.